TC de tórax

Hallazgos:
Árbol tráqueo-bronquial principal permeable. Grandes vasos mediastínicos de trayecto y calibre normal. Pulmones adecuadamente insuflados. Pequeño foco de condensación periférico en la zona basal derecha. Mínimo enfisema paraseptal en lóbulos superiores. Nódulo paracisural en el segmento superior del lóbulo inferior izquierdo de 5 mm. No se observa derrame pleural. Conglomerado de adenopatías subcarinales. Corazón de tamaño normal.

Impresión:
Adenopatías mediastínicas subcarinales. Nódulo pulmonar de aspecto indeterminado. Condensación periférica basal derecha.